TC de tórax
Descripción de hallazgos: Tráquea y bronquios principales permeables. Estructuras vasculares mediastínicas de trayecto y calibre normal. No se observa linfonodos mediastínicos aumentados de tamaño. Pequeños nódulos pulmonares sin cambios con respecto a tomografía computada del año 2013. Pequeñas bulas en el vértice ambos lóbulos superiores, sin cambios. Corazón de tamaño normal. Pericardio fino. No se observa derrame pleural.
Impresión: Pequeños nódulos pulmonares estables en tamaño en mas de dos años de control (comportamiento benigno)